Hallazgos:
Se observa un defecto de llene hipodenso, parcial, en la rama para el segmento posterior del lóbulo inferior izquierdo. Tronco de la arteria pulmonar de 26 mm de diámetro. Cámaras cardiacas de tamaño conservado, con relación VD/VI < 1. Grandes vasos mediastínicos sin alteraciones. No se observan linfonodos mediastínicos aumentados de tamaño. Superficies pleurales y pericardio sin alteraciones. Árbol traqueo-bronquial principal permeable. No se observan imágenes de condensación ni nódulos mayores a 4mm. Atelectasia subsegmentaria en la língula. Esqueleto torácico sin lesiones traumáticas ni infiltrativas evidentes.

Impresión:
Hallazgos compatibles con pequeño trombo parcial en la rama de la arteria pulmonar para el segmento basal posterior del lóbulo inferior izquierdo. Atelectasia subsegmentaria en la língula.